HALLAZGOS: Tráquea y bronquios principales permeables. En el parénquima pulmonar no se visualizan focos de condensación ni nódulos pulmonares. Superficies pleurales y pericardio sin alteraciones. Corazón de tamaño conservado. Grandes vasos mediastínicos permeables y de calibre conservado. Ateromatosis aórtica descendente parcialmente calcificada. No se observan lesiones óseas destructivos
IMPRESIÓN: Ateromatosis aórtica.